INFORME DE TC DE TÓRAX
DESCRIPCIÓN DE HALLAZGOS: Tráquea y bronquios principales permeables. No se observa focos de condensación. Persiste nódulo en vidrio esmerilado en el segmento anterior del lóbulo superior derecho de 8 mm (imagen 75), sin cambios. Atelectasia parcial del segmento medial del lóbulo medio, segmento inferior de la língula y de lóbulos inferiores. Ha aparecido moderado derrame pleural izquierdo. El derrame pleural derecho se mantiene de moderada cuantía. Corazón de tamaño normal. Pericardio sin alteraciones. Grandes vasos mediastínicos de tamaño normal. El tronco de la arteria pulmonar mide 22 mm. No se identifican linfonodos mediastínicos aumentados de tamaño. Esqueleto óseo sin lesiones destructivas. Imagen esclerótica de 7 mm en la lámina derecha de T8, posiblemente foco de exostosis, sin cambios. Nódulos tiroideos hipodensos bilaterales de hasta 10 mm. Cambios postquirúrgicos en esófago distal.
IMPRESIÓN DIAGNÓSTICA: Nódulo en vidrio esmerilado persistente en el lóbulo superior derecho. Moderado derrame pleural bilateral, a izquierda de reciente aparición. Nódulos tiroideos.